Tomografía computada de tórax

Descripción de hallazgos:
Examen técnicamente adecuado, con buena opacificación de la arteria pulmonar y sus ramas. No se observan defectos de llene en el árbol arterial pulmonar compatibles con trombos. Cámaras cardiacas de tamaño conservado, con relación VD/VI < 1. Grandes vasos mediastínicos sin alteraciones. Tronco de la arteria pulmonar de 16 mm de diámetro. Árbol traqueo-bronquial principal permeable. Pulmones adecuadamente insuflados, sin imágenes de condensación ni nódulos. No se observan linfonodos mediastínicos aumentados de tamaño. Leve engrosamiento pleural derecho. No se observa derrame pleural. Esqueleto torácico sin lesiones traumáticas ni infiltrativas evidentes. Dilatación del sistema de la vena ácigos.

Impresión:
Examen sin evidencias de tromboembolismo pulmonar.